Antecedente: Enfermedad pulmonar intersticial, nódulo pulmonar, control. Se dispone estudio previo entre ellos tomografía del 26/04/18.

Impresión:
Vía aérea central permeable. Alteración de arquitectura pulmonar caracterizada por opacidad reticulares, algunas bronquiectasias por tracción y vidrio esmerilado concordante, de distribución preferente basal y periférica, sin panal. Respecto a estudio previo no hay variaciones significativas. Nódulo subpleural de 5 mm en lóbulo inferior izquierdo (imagen 255). El nódulo descrito, además de otros nódulos subpleurales con aspecto de linfonodos no ha variado, y no observo nuevos nódulos pulmonares. Corazón y vasos mediastínicos de calibre y trayecto normal, mínima calcificación de aorta torácica. Escasos ganglios calcificados en el mediastino subcarinal e hilio pulmonar derecho, de aspecto residual. La imagen de abdomen superior muestra un quiste cortical en polo superior del riñón izquierdo, que no ha variado. Impresión: Enfermedad pulmonar difusa con elementos de fibrosis, sin variación morfológica significativa al comparar con estudio previo. Nódulo pulmonar, de aspecto benigno y que ha permanecido estable.